DESCRIPCIÓN DE HALLAZGOS: Examen técnicamente adecuado, con buena opacificación de la arteria pulmonar y sus ramas. No se observan defectos de llene en el árbol arterial pulmonar compatibles con trombos. Tronco de la arteria pulmonar de 26 mm de diámetro. Relación VD/VI < 1. Ambos valores en rango normal. Placas de ateroma calcificadas en aorta torácica y troncos supraaórticos. No se observan linfonodos mediastínicos aumentados de tamaño. Cardiomegalia. Pericardio sin alteraciones. Leve derrame pleural izquierdo. Árbol traqueo-bronquial principal permeable. Pulmones adecuadamente insuflados, sin imágenes de condensación ni nódulos. Enfisema centrolobulillar bilateral de preferencia en lóbulos superiores. Esqueleto torácico sin lesiones.
IMPRESIÓN: Examen sin evidencias de tromboembolismo pulmonar. Enfisema centrolobulillar. Extensa ateromatosis calcica aórtica y troncos supraaórticos.